Tomografía computada de tórax

Hallazgos:
Árbol traqueo bronquial principal permeable. Engrosamiento bronquial bilateral de predominio en lóbulos inferiores. Han aparecido opacidades en vidrio esmerilado subpleurales y perihiliares, principalmente en lóbulos superiores y regiones basales, asociadas a un leve engrosamiento septal interlobulillar. Nódulo pulmonar en el segmento apical derecho, de 7 mm, de menor tamaño que en el examen del año 2011 (medía 14), de aspecto cicatricial. Atelectasia subsegmentaria basal izquierda. Escaso derrame pleural izquierdo y escasa cantidad de líquido pericárdico. Leve engrosamiento pleural bilateral. Corazón de tamaño normal. Grandes vasos mediastínicos de trayecto y calibre conservado. Tronco bovino. Se observan adenopatías mediastínicas, paratraqueales derechas, subcarinales y para aórticas, no visualizadas en examen anterior. No se observan lesiones traumáticas ni infiltrativas en el esqueleto torácico.

Impresión:
Los hallazgos descritos sugieren un compromiso inflamatorio-infeccioso bronquial y parenquimatoso. Sus características no son típicas pneumocystis y el diagnóstico diferencial incluye también una etiología bacteriana. Adenopatías mediastínicas de aspecto reactivo. Escaso derrame pleural izquierdo y pericárdico. Nódulo del segmento apical del lóbulo superior derecho, de menor tamaño que el examen anterior, de aspecto cicatricial.